Hallazgos:
Tráquea y bronquios permeables y de calibre normal. No se observan nódulos pulmonares. Leve derrame pleural derecho. Condensación en el lóbulo inferior derecho asociado al derrame. Corazón aumentado de tamaño. La aorta ascendente mide 36 mm y la descendente 28 mm. La arteria pulmonar principal mide 27 mm. Calcificaciones parietales aórticas y de arterias coronarias. Adenopatías paracardiacas, la mayor de ellas de 16 mm. Adenopatías en la cadena mamaria derecha alta, la mayor de ellas de 10 mm. Adenopatía paraesofágica superior de 11 mm. No se identifican lesiones óseas.

Impresión:
Derrame pleural derecho. Condensación en el lóbulo inferior asociado al derrame. Ateromatosis aórtica y de arterias coronarias. Adenopatías mediastínicas y en la cadena mamaria derecha.